Hallazgos: Árbol traqueo-bronquial principal permeable. Impactaciones mucosas en los bronquios subsegmentarios para los lóbulos inferiores. Pequeñas focos de condensación, perihiliares peribroncovasculares en todos los lóbulos pulmonares, algunos de ellos presentan halo en vidrio esmerilado. Extensos focos de condensación en ambos lóbulos inferiores. Trazas de enfisema centrolobulillar y leve enfisema paraseptal de predominio en lóbulos superiores. Nódulo subsólido de 10 mm en el segmento superior del LII (imagen 224), indeterminado. Nódulo calcificado de 5 mm en la língula, benigno. Bandas atelectásicas en ambos lóbulos inferiores. Pleural sin alteraciones. Corazón de tamaño normal. Calcificaciones coronarias y en el plano valvular aórtico. Grandes vasos mediastínicos de trayecto y calibre normales. Ateromatosis cálcica del arco aórtico, vasos supraaórticos y aorta descendente. Adenopatías calcificadas hiliares izquierdas. No se observan lesiones óseas de aspecto agresivo. Hernia de Bochdalek derecha. Colelitiasis. Quiste renal derecho parcialmente caracterizable.
Impresión: Focos de condensación perihiliares, con halo en vidrio esmerilado, asociados a condensaciones bibasales. Hallazgos imagenológicos inespecíficos para neumonía COVID 19, por lo que se debe incluir este y otros diagnósticos diferenciales. Enfisema pulmonar. Nódulo pulmonar subsólido del lóbulo inferior izquierdo, de naturaleza indeterminada, se sugiere controlar. Ateromatosis aortocoronaria.